TC de tórax

Antecedentes clínicos:
Observación neumonía complicada.

Descripción de hallazgos:
Artefacto de movimiento respiratorio, que limita la evaluación parenquimatosa. Tráquea y bronquios principales permeables. Engrosamiento bronquial bilateral, mayor en lóbulos inferiores. Banda parenquimatosa del lóbulo superior derecho de aspecto cicatricial, asociada a bronquiectasia. Imagen de condensación en segmento basal posterior del lóbulo inferior izquierdo, asociado a engrosamiento y ocupación bronquial en segmentos basales ipsilaterales. Además se identifican opacidades centrolobulillares en segmento posterior de lóbulo superior derecho, língula y lóbulo inferior izquierdo. Opacidades subpleurales en el aspecto posterior del lóbulo inferior derecho, posiblemente atelectásicas. Quiste aéreo aislado de 10 mm en lóbulo superior derecho. Nódulo pulmonar sólido de 5 mm en lóbulo superior derecho (imagen 122). Corazón aumentado de tamaño, con aumento de tamaño de cavidades izquierdas. Extensas calcificaciones en vasos coronarios y algunas en el plano valvular aórtico. Aorta torácica elongada, de calibre conservado, con calcificaciones parietales. Troncos supraaórticos con calcificaciones parietales. Leve derrame pleural bilateral y mínima cantidad de líquido pericárdico. No se observan linfonodos mediastínicos mayores de 10 mm. Esqueleto torácico sin lesiones destructivas evidentes. Cambios degenerativos en columna dorsal, con disminución de altura del aspecto anterior de cuerpos vertebrales dorsales medios e inferiores. Nódulo tiroideo izquierdo de 9 mm.

Impresión:
Foco de condensación basal izquierdo y opacidades centrolobulillares bilaterales, de aspecto inflamatorio infeccioso. Leve derrame pleural bilateral. Cardiomegalia, con dilatación de cavidades izquierdas. Ateromatosis aortocoronaria y de vasos supraaórticos. Nódulo tiroideo izquierdo.